INFORME DE TC DE TÓRAX

HALLAZGOS:
Árbol traqueobronquial principal permeable. Secreciones traqueales escasas. Pulmones sin imágenes de condensación ni nódulos sospechosos. Nódulo pulmonar calcificado de 5 mm en el lóbulo superior derecho, benigno. Superficies pleurales y pericardio sin alteraciones. Grandes vasos mediastínicos de calibre conservado, con calcificaciones parietales en aorta y en algunas ramas abdominales visibles. No se identifican adenopatías mediastínicas ni hiliares. Corazón de tamaño normal. Calcificaciones coronarias. No se observan lesiones óseas destructivas en esqueleto torácico. Aumento del tamaño tiroideo con nódulos y calcificaciones bilaterales, sin cambios.

IMPRESIÓN:
Examen sin evidencia de diseminación torácica. Ateromatosis aortocoronaria. Bocio nodular.